TC de tórax

Hallazgos:
Vía aérea principal permeable. Vidrio esmerilado difuso bilateral, extenso, compromete las regiones medias e inferiores de ambos pulmones y la periferia de los lóbulos superiores. Algunos focos de condensación pequeños en banda en los lóbulos inferiores. No se observa derrame pleural. Grandes vasos mediastínicos de calibre normal. Calcificaciones parietales aórticas. La arteria pulmonar mide 30 mm. Corazón de tamaño normal. No se observa derrame pericárdico. Pequeña hernia hiatal por deslizamiento. No se identificaron adenopatías ni lesiones óseas de carácter agresivo. Secuela de fractura del octavo arco costal posterior izquierdo. Cambios degenerativos glenohumerales derechos. Disminución difusa de la densidad hepática, compatible con esteatosis.

Impresión:
Hallazgos altamente sugerentes de neumonía por Covid 19. Ateromatosis aórtica. Pequeña hernia hiatal.